TC de tórax
Hallazgos: Árbol tráqueo-bronquial principal permeable. Nódulo sólido de 12 mm de contornos lobulados en el lóbulo medio (imagen 88). Nódulo sólido de 9 mm. en el segmento basal lateral del LII (imagen 92). Nódulos solidos de 3 mm en el segmento lingular inferior (imagen 83 y 87) Nódulo sólido de 4 mm en el segmento basal lateral del LID (imagen 103). Grandes vasos mediastínicos de trayecto y calibre normal. Placas ateromatosas en el arco aórtico y vasos supraaórticos, algunas de ellas calcificadas. Corazón de tamaño normal. Pleura y pericardio sin alteraciones. No se observa linfonodos mediastínicos mayores a 10 mm. Linfonodos axilares derechos aumentados de tamaño. Quiste hepático de 11 mm en el segmento II.
Impresión diagnóstica: Nódulos pulmonares compatibles con metástasis. Ateromatosis aórtica y de vasos supraaórticos.